INFORME DE TC DE TÓRAX
HALLAZGOS: Se obtiene una adecuada opacificación de la arteria pulmonar y sus ramas, no se observan imágenes endoluminales sugerentes de trombosis. Tronco de arteria pulmonar de calibre normal, mide 2,4 cm. Relación VD/VI menor a 1. Corazón de tamaño normal. No se observa derrame pericárdico. Aorta de trayecto y calibre normal. Árbol tráqueo-bronquial principal permeable. Pulmones bien insuflados, sin imágenes de condensación. Fenómenos hipoventilatorios bibasales. No se observa derrame pleural. No se observa linfonodos mediastínicos aumentados de tamaño.
IMPRESIÓN: Examen negativo para TEP.